Tomografía computada de tórax

Hallazgos:
Árbol tráqueo-bronquial principal permeable. No se identifican focos de condensación ni nódulos. Atelectasia subsegmentaria basal posterior izquierda. No se observa derrame pleural ni neumotórax. No se observa linfonodos mediastínicos aumentados de tamaño. Grandes vasos mediastínicos de trayecto y calibre normal. El tronco de la arteria pulmonar mide 26 mm. Ateromatosis calcica aortica y coronaria. Corazón aumentado de tamaño. Esófago dilatado en su segmento medial.

Impresión diagnóstica:
Ateromatosis aortica y coronaria.